Informe de TC de tórax

Hallazgos:
Árbol tráqueo-bronquial principal permeable. Campos pulmonares sin imágenes de condensación. Los nódulos descritos previamente; tres nódulos en el LSD de 2 y 3 mm (imagen 34, 44), nódulo en el LSI de 3 mm (imagen 23) y otro de 2 mm en LII (imagen 83), sin cambios de tamaño. No han aparecido nuevos nódulos mayores a 4 mm. Ya no se observa la opacidad en vidrio esmerilado descrita previamente.. Banda atelectásica en segmento superior del LID y segmento lingular inferior sin cambios. Corazón de tamaño normal, pericardio fino. Grandes vasos mediastínicos de trayecto y calibre normal. No se observan linfonodos mediastínicos aumentados de tamaño. Superficies pleurales y pericardio sin alteraciones. No se observa derrame pleural, ni neumotórax. Esqueleto torácico sin lesiones traumáticas ni infiltrativas. Pequeño cálculo renal izquierdo de 3 mm.

Impresión:
Pequeños nódulos pulmonares bilaterales estables.